Informe de TC de tórax
Hallazgos: Vía aérea central permeable. Parénquima pulmonar de volumen normal, con retículo fina intralobulillar, bronquiectasias por tracción, sin panal, con distribución preferente basal y periférica, con leve progresión del retículo y de la fibrosis respecto a estudio previo. No se identifican imágenes de condensación ni nódulos sospechosos. Calcificaciones en el pulmón derecho, la mayor de 7 mm. Superficies pleurales sin alteraciones. Corazón de tamaño conservado. Pericardio sin alteraciones. Ateromatosis coronaria. Grandes vasos del mediastino de calibre y trayecto normal. Ateromatosis aórtica parcialmente calcificada. Ganglio calcificado en la región subcarinal e hilio pulmonar derecho, compatible con enfermedad granulomatosa antigua. No se identifican linfonodos mediastínicos mayores de 10 mm. Esqueleto torácico sin lesiones agresivas.
Impresión: Enfermedad pulmonar intersticial difusa, con signos de leve progresión, con patrón de probable UIP. Ateromatosis aorto-coronaria.